Tomografía computada de tórax
Descripción de hallazgos: Arteria pulmonar permeable, de calibre normal, mide 2,3 cm a nivel del tronco, alcanza una densidad tras la administracion de contraste de 240 UH. No se observan defectos de llene sugerentes de tromboembolismo pulmonar. Aorta permeable, de calibre normal. Corazón de tamaño normal, con relación VD/VI menor de 1. No se observan linfoadenopatías mediastínicas. Traquea y bronquios principales permeables. Pulmones bien insuflados. No se observan focos de condensación ni masas pulmonares. No se observa derrame pleural. En cortes abdominales se observa nefrolitiasis bilateral no obstructiva.
Impresión: Examen sin signos de tromboembolismo pulmonar.